INFORME DE TC DE TÓRAX

DESCRIPCIÓN DE HALLAZGOS:
El tronco de la arteria pulmonar y sus ramas se opacifican adecuadamente tras la administración de medio de contraste. Se observa un pequeño defecto de llene parcial del segmento basal anteromedial izquierdo, no presente en examen previo. El trombo de arteria interlobar izquierda ha desaparecido al igual que el de la bifurcación de las ramas segmentarias basales anterior y lateral. No se observan nuevos trombos. La relación ventrículo derecho - izquierdo es cercana a 1. El tronco de la arteria pulmonar mide 21 mm de diámetro. Aorta y grandes vasos permeables. No se identifica linfonodos mediastínicos mayores de 10 mm de diámetro. Corazón de tamaño conservado. No se identifica derrame pericárdico. Pequeñas bandas atelectasicas subsegmentarias bibasales. No se observa derrame pleural.

IMPRESIÓN DIAGNÓSTICA:
Tromboembolismo pulmonar de la rama segmentaria anteromedial basal izquierda, no oclusivo, sin signos de sobrecarga del ventrículo derecho.